TC DE TÓRAX
HALLAZGOS: Examen técnicamente adecuado, con buena opacificación de la arteria pulmonar y sus ramas. No se observan defectos de llene en el árbol arterial pulmonar. Tronco de la arteria pulmonar de 25 mm de diámetro. Cámaras cardiacas de tamaño conservado, con relación VD/VI < 1. Grandes vasos mediastínicos de calibre y trayecto conservados. No se observan linfonodos mediastínicos aumentados de tamaño. No se observa derrame pleural ni pericárdico. Árbol traqueo-bronquial principal permeable. Bandas atelectásicas basales posteriores bilaterales. No se observan nódulos pulmonares sospechosos. Esqueleto torácico sin lesiones traumáticas ni destructivas. Enfisema subcutáneo asociado a aumento de la densidad y liquido laminar del tejido celular subcutáneo, en ambas regiones pectorales, y en axila derecha, compatible con cambios postquirúrgicos.
IMPRESIÓN: Examen sin evidencias de tromboembolismo pulmonar. Cambios postquirúrgicos en regiones pectorales, y región axilar derecha.